Tomografía computada de tórax

Descripción de hallazgos:
Tráquea y bronquios principales permeables. No se observan imágenes de condensación ni nódulos mayores de 4 mm. Bandas atelectásicas bibasales. No se observa derrame pleural. En este estudio contrastado no angiográfico se observa dilatación y defecto de llene intraluminal compatible con trombo en la bifurcación de las ramas subsegmentarias basales posteriores de la arteria pulmonar derecha. Grandes vasos mediastínicos de trayecto y calibre conservado. Corazón de tamaño normal. No se observa desviación del septo ni signos de sobrecarga a derecha. No se observan linfonodos mediastínicos aumentados de tamaño. Vía venosa central yugular derecha con extremo en vena cava superior. Lesiones osteolíticas con componente de partes blandas que comprometen las vértebras T12 y L1, mayor hacia la derecha y que se extienden al canal raquídeo, comprimiendo la médula espinal. En dicha región hay algunos cambios de aspecto postquirúrgico, con burbujas de gas y una sonda de drenaje comunicada al exterior.

Impresión:
Tromboembolismo pulmonar subsegmentario basal derecho, sin signos de sobrecarga ventricular derecha. Lesiones osteolíticas con componente de partes blandas vertebrales dorsolumbares, compatibles con implantes secundarios.